HALLAZGOS:
Árbol tráqueo-bronquial principal permeable. No se observan focos de condensación. Aumento de tamaño del nódulo pulmonar sólido ubicado en segmento superior y parte del segmento basal lateral del lóbulo inferior derecho, actualmente con características de masa lobulada y espiculada de 32 mm de diámetro mayor, (28 mm enero 2014 y 24 mm el 2013), asociada a banda atelectásica hacia la región basal posterior ipsilateral. Nódulos pulmonares de 5 y 4 mm de naturaleza indeterminada, en el segmento anterior del lóbulo superior izquierdo, estables con respecto a estudio previo. Persisten áreas de enfisema pulmonar centrolobulillar y paraseptal en lóbulos superiores. Áreas de atenuación en mosaico en lóbulos superiores. Corazón de tamaño normal. Grandes vasos mediastínicos de trayecto y calibre normal. Ateromatosis aórtica, coronaria y de troncos supraaórticos. No se observa derrame pleural. No se observa linfonodos mediastínicos aumentados de tamaño. Fracturas costales bilaterales con signos reparativos.

IMPRESIÓN:
Masa pulmonar derecha de mayor tamaño que en estudio previo. Nódulos pulmonares en el lóbulo superior izquierdo de naturaleza indeterminada, estables en tamaño. Enfisema pulmonar Ateromatosis aórtica y coronaria